Tomografía computada de tórax

Hallazgos:
Árbol tráqueo bronquial principal permeable. Foco de condensación en cuña del segmento basal lateral del LII, rodeado de vidrio esmerilado. Opacidad alargada lobulada del segmento basal posterior del LID, de mayor tamaño que en exámenes previos y con mayor componente atelectásico distal. Foco de relleno alveolar con halo en vidrio esmerilado basal posterior en el lóbulo inferior derecho. Material de sutura en superficie del segmento medial del lóbulo medio, asociado a opacidad pulmonar alargada, posiblemente postquirúrgica. No se observa derrame pleural. Trombo de la arteria interlobar, del lóbulo medio, segmentos basales del LID y de segmento basal lateral del LII, sin cambios respecto a estudios previos. Ha aumentado el diámetro del tronco de la arteria pulmonar, actualmente mide 26 mm (examen previo 18 mm). Cámaras cardíacas de tamaño conservado, con relación VD / VI menor a 1. Neumopericardio leve. Resto de grandes vasos mediastínicos de trayecto y calibre normales. Leve neumotórax derecho. Tubo de drenaje pleural derecho con extremo distal en región apical lateral del espacio pleural. No se observa linfonodos mediastínicos aumentados de tamaño ni lesiones óseas de aspecto agresivo. Prótesis humeral derecha. Aumento de volumen y densidad de las partes blandas de la región perihumeral y supraclavicular derecha, con algunas burbujas de gas en su espesor. Sonda de alimentación con extremo distal avanzado hacia el abdomen. Mínimo enfisema de partes blandas torácico derecho.

Impresión:
Signos de tromboembolismo pulmonar reciente bilateral, de similar extensión. Focos de condensación en lóbulos inferiores, que pueden corresponder a infartos pulmonares. El foco basa derecho plantea por su evolución el diagnóstico diferencial de embolía tumoral. Leve neumotórax derecho y leve neumomediastino. Aumento de volumen y densidad de las partes blandas perihumerales derechas, que puede ser de origen postquirúrgico o neoplásico. Correlacionar con antecedentes.